Hallazgos:
Tráquea y bronquios permeables, de calibre normal. Pequeños nódulos pulmonares sin cambios significativos al comparar con estudios previos. Persisten signos de enfermedad pulmonar intersticial fibrosa de similares características a las observadas en estudio de Junio del 2012. No se observa derrame pleural. Grandes vasos y corazón sin variaciones. Linfonodos hiliares y mediastínicos de tamaño normal. Arterosclerosis aórtica y de arterias coronarias.

Impresión:
Pequeño nódulos pulmonares sin cambios. Enfermedad pulmonar intersticial fibrosa sin variaciones significativas al comparar con examen anterior.